TC de tórax
Hallazgos: En el segmento anterior del lóbulo superior derecho, se identifica una masa cavitada, que amputa el bronquio segmentario del LSD y se extiende al arco anterior de la primera y segunda costilla derecha, erosionándolas y comprometiendo su cortical y que mide 4 x 6 x 9 cm. No se evidencia compromiso categórico del mediastino ni de los grandes vasos. Opacidades retractiles de aspecto cicatricial en segmentos apicales de los lóbulos superiores. Enfisema paraseptal y centrolobulillar de ambos lóbulos superiores y segmentos apicales de ambos lóbulos inferiores. Opacidades en vidrio esmerilado parchadas en língula y lóbulo inferior izquierdo. No se observa derrame pleural ni placas calcificadas. Corazón de tamaño normal. Pericardio sin alteraciones. Placas de ateroma calcificadas en aorta torácica y arterias coronarias. No se observan linfonodos mediastínicos aumentados de tamaño.
Impresión: Masa pulmonar cavitada en el lóbulo superior derecho, de aspecto neoplásico, que compromete el arco anterior de la primera y segunda costilla ipsilateral. Enfisema pulmonar. Ateroesclerosis aortocoronaria. Opacidades en vidrio esmerilado en língula y lóbulo inferior izquierdo, que pueden tener un origen inflamatorio-infeccioso.